Informe de TC de tórax

Descripción de hallazgos:
Tráquea de pared engrosada y significativamente disminuida de diámetro, especialmente cercano a la carina. En la región superior derecha ha aumentado de tamaño la masa pulmonar, que oblitera totalmente el bronquio para el segmento anterior de lóbulo superior. También ha aumentado de tamaño el nódulo adyacente en el lóbulo superior que media 9 mm y actualmente mide 2,7 cm. También han aumentado de tamaño las adenopatías mediastínicas, la mayor de las cuales se ubican en situación para traqueal derecha, mide 4,8 cm. Ha aumentado significativamente de tamaño una adenopatía preaórtica que previamente media 1,2 cm y actualmente mide 2,8. Han aparecido adenopatías hiliares contra laterales. Condensación del segmento anterior del lóbulo superior. Adenopatía hiliar derecha inferior de 2,2 cm. Bandas atelectásicas basales bilaterales. Han regresado los focos de condensación en lóbulos inferiores visibles en estudio de Octubre. Enfisema pulmonar más evidente en las regiones superiores. No observan signos de tromboembolismo pulmonar.

Impresión:
Masa pulmonar central derecha de aspecto neoplásico asociado a nódulo satélite y adenopatías mediastínicas e hiliares ipsi y contralaterales. Estenosis significativa de la tráquea.